Tomografía computada de tórax

Descripción de hallazgos:
Cambios postquirúrgicos de segmentectomías parciales del lóbulo superior e inferior derechos y secundarios a radioterapia. La imagen de partes blandas retráctil del hilio y aspecto superior del lóbulo inferior derecho se mantiene sin cambios de tamaño ni aparición de nódulos sospechosos adyacentes, así como la banda parenquimatosa periférica del lóbulo medio. No han aparecido nódulos sospechosos. De similar extensión las pequeñas opacidades nodulares centrolobulillares en vidrio esmerilado bilaterales. Superficies pleurales sin alteraciones. Cavidades izquierdas prominentes, especialmente la aurícula. Pericardio sin alteraciones. Grandes vasos mediastínicos de calibre y tamaño normal. Ateromatosis aórtica parcialmente calcificada. Linfonodos mediastínicos e hiliares de tamaño normal. Leve aumento de tamaño de arterias bronquiales derechas, sin cambios. Nódulo tiroideo derecho sin cambios. Esqueleto torácico sin lesiones agresivas. Hemangioma en el cuerpo de T3. Acentuada espondilosis y osteocondrosis dorsal. Lesión de estirpe lipomatosa en la región dorsal intermuscular derecha de similar tamaño.

Impresión:
Cambios postquirúrgicos y secundarios a radioterapia en la región central hiliar y el lóbulo inferior derecho, estables. Resto del estudio sin variaciones.